Informe de TC de tórax

Descripción de hallazgos:
Árbol traqueo-bronquial principal permeable. Persiste vidrio esmerilado extenso parcheado bilateral, similar a estudio anterior. No se observa focos de condensación. Disminución significativa de tamaño de la masa neoplásica mamaria derecha, actualmente es poco delimitada, mide 18 x 23 mm (antes medía 33 x 40 mm). Estabilidad en el tamaño y número de los múltiples nódulos sólidos bilaterales de distribución aleatoria. Superficie pleural y pericardio sin alteraciones. Corazón de tamaño normal. Grandes vasos mediastínicos de calibre y trayecto conservados. Adenopatía paratraqueal derecha de 10 mm, hiliar derecha de 13 mm y adenopatía subcarinal de 12 mm, parcialmente calcificadas. No se identifican otros linfonodos mediastínicos mayores de 10 mm. Pequeño linfonodo paracardíaco derecho de 7 mm. Adenopatía cervical inferior derecha de 12 mm sin cambios. Cambios degenerativos en columna dorsal. No se identifica lesiones óseas infiltrativas ni destructivas. Hernia hiatal por deslizamiento. Pequeños nódulos hipodensos en el lóbulo tiroideo izquierdo.

Impresión:
Significativa disminución de tamaño de la masa mamaria derecha y estabilidad de los múltiples nódulos sólidos bilaterales. Adenopatías mediastínicas y cervical inferior derecha, sin aumento de tamaño significativo. Enfermedad pulmonar difusa no fibrosante caracterizada por vidrio esmerilado bilateral persistente. Entre los diagnósticos diferenciales considerar toxicidad por drogas y neumonitis por hipersensibilidad subaguda.